Hallazgos: Tráquea y bronquios principales permeables. No se observan imágenes de condensación. Persisten los nódulos pulmonares bilaterales, algunos de los cuales han disminuido levemente de tamaño. A modo ejemplo los nódulos de 5 mm en lóbulo medio (imagen 228) y en lóbulo inferior derecho (imagen 216) antes medían 6 mm, el nódulo de mayor tamaño actualmente de 14 mm en lóbulo superior izquierdo (imagen 182) antes medía 15 mm y un nódulo de 9 mm en lóbulo inferior izquierdo (imagen 262), se ha cavitada parcialmente y antes medía 11mm. Los restantes nódulos permanecen en su mayoría de similar tamaño. No se han agregado nuevas lesiones nodulares pulmonares. Bandas parenquimatosas atelectásicas subsegmentaria bilaterales. No se observa derrame pleural. Corazón de tamaño normal. Pericardio sin alteraciones. Aorta torácica de calibre y trayecto normal, con placas de ateroma parcialmente calcificadas en las paredes. No se han agregado adenopatías en mediastino. Discreta hernia hiatal. No se observan lesiones óseas de aspecto agresivo en esqueleto torácico. Catéter venoso yugular derecho con extremo distal en vena cava superior.
Impresión diagnóstica: Leve disminución y/o estabilidad en tamaño de los nódulos pulmonares respecto al control previo. No han aparecido nuevos nódulos pulmonares.